DESCRIPCIÓN DE HALLAZGOS:
Árbol traqueo-bronquial principal permeable. Opacidades hipoventilatorias posteriores bilaterales. No se observan imágenes de condensación, ni nódulos pulmonares mayores a 4 mm. Superficies pleurales y pericardio sin alteraciones. Corazón de tamaño normal Grandes vasos mediastínicos de trayecto y calibre normales. No se observan linfonodos mediastínicos aumentados de tamaño. Esqueleto torácico sin lesiones traumáticas ni infiltrativas Pequeña hernia hiatal por deslizamiento.

IMPRESIÓN DIAGNÓSTICA:
Examen sin hallazgos de significado patológico.